TC DE TÓRAX
HALLAZGOS: En mediastino posterior, adyacente al segmento distal de la tráquea intratorácica, se identifica una masa con realce heterogéneo, que estenosa parcialmente la vía aérea sin ocluirla y que no presenta planos de clivaje con el esófago ni la pared traqueal, aunque impresiona depender de la pared de esta última, mide aproximadamente de 36 mm. El resto de la vía aérea principal se visualiza permeable, con engrosamiento difuso de las paredes bronquiales. Opacidades de relleno alveolar en segmentos basales posteriores izquierdos, sugerentes de neumonía en evolución. Opacidades intersticiales irregulares asociadas a leve retículo periférico. Imagen nodular parcialmente calcificada adyacente la cisura menor, mide aproximadamente 12 mm. Pequeños nódulos pulmonares bilaterales calcificados. Moderado enfisema paraseptal y centrolobulillar, de predominio en ambos lóbulos superiores. Superficies pleurales y pericardio sin alteraciones. Corazón de tamaño normal. Grandes vasos mediastínicos de trayecto y calibre normales. Extensa ateromatosis parcialmente calcificada aortocoronaria y de troncos supraaórticos. Calcificaciones en anillo valvular aórtico. Adenopatías mediastínicas paratraqueales inferiores derechas y subcarinales, que miden hasta 30 x 15 mm. Esqueleto torácico sin lesiones en destructivas ni infiltrativas evidentes. Cambios degenerativos dorsales multisegmentaria, con osificación del ligamento longitudinal común anterior.
IMPRESIÓN: Opacidades de relleno alveolar en la base pulmonar izquierda sugerentes de neumonía en evolución. Moderado enfisema pulmonar. Masa en el mediastino posterior adyacente a la tráquea intratorácica distal de aspecto neoplásico, puede tener un origen traqueal o esofágico. Adenopatías mediastínicas. Ateromatosis aortocoronaria y de troncos supraaórticos.